TC de tórax
Antecedentes: Dolor torácico.
Hallazgos: Adecuado contraste arteria pulmonar y sus ramas principales. No se observa defectos de llene compatible con trombos. Tronco arterial pulmonar de calibre normal. Corazón de tamaño normal. No se observa derrame pericárdico. Aorta de calibre normal. Calcificaciones parietales en aorta descendente y arterias coronarias. No se observa derrame pleural. Linfonodos mediastínicos de tamaño normal. Pequeño linfonodos hiliares bilaterales, inespecíficos. Vía aérea principal permeable. Secreciones en el bronquio fuente derecho. No se observa focos de condensación. Leve enfisema paraseptal en lóbulos superiores. Aumento tamaño del lóbulo tiroideo derecho, con un nódulo hipodenso de 33 mm, que determinaleve desviación de la tráquea hacia contralateral. Esqueleto torácico sin lesiones destructivas.
Impresión: Sin evidencia de tromboembolismo pulmonar. Leve enfisema pulmonar. Bocio y nódulo tiroideo derecho. Ateromatosis aortocoronaria.